HALLAZGOS:
Marcado artefacto de movimiento, especialmente en la región inferior del tórax, que degrada la calidad del estudio. Vía aérea principal permeable. No se observa focos de condensación ni nódulos pulmonares sospechosos. Atelectasias bibasales. No se observa derrame pleural. El tronco de la arteria pulmonar mide 32 mm. Restantes vasos del mediastino de calibre conservado, con calcificaciones parietales aórticas y en troncos supraaórticos. Corazón de tamaño conservado. Calcificaciones en arterias coronarias. Linfonodos mediastínicos de tamaño normal. Marcapasos pectoral izquierdo con electrodos con extremos en aurícula y ventrículo derechos. Esqueleto torácico sin lesiones destructivas.

IMPRESIÓN:
Aumento de calibre del tronco de la arteria pulmonar. Ateromatosis aorto-coronaria y de troncos supraaórticos.